TC de tórax

Descripción de hallazgos:
Se observa una prótesis de la unión gastroesofágica, la cual flanquea una lesión tumoral, que mide 49 mm. Hay múltiples ganglios mediastínicos inferiores a 10 mm. Aorta torácica con moderada calcificación del arco y segmento descendente. Acentuada calcificación coronaria. Calcificacion del anillo de válvula mitral. Corazón de tamaño normal. Tráquea y bronquios principales permeables. Opacidades reticular fina de distribución preferente periférica asociada a algunas áreas de atrapamiento aéreo. En el segmento inferior de la língula se observa un nódulo de 9 mm. En el segmento medial del LM nodulo de 5 mm. En LSD nodulo de 3,5 mm. No observo lesiones óseas.

Impresión:
Lesión de aspecto neoplásica de la unión gastroesofágica. Protesis endoluminal in situ. Nódulos pulmonares. Alteración pulmonar intersticial de patrón no específico. Signos de valvulopatía aórtica. Ateromatosis coronaria.